Informe de TC de tórax

Hallazgos:
Traquea y bronquios fuentes permeables. Bronquiectasias cilíndricas y quísticas y bronquiolectasias difusas bilaterales. Numerosos nódulos pulmonares bilaterales, la mayoría parcialmente calcificados, algunos con distribución en árbol en brote, predominando en los lóbulos superiores y segmentos basales del lóbulo inferior izquierdo, el mayor de ellos en el segmento basal posterior de 28 mm, con broncograma aéreo. Ascenso del hemidiafragma izquierdo. Fenómenos atelectásicos en los lóbulos inferiores y lóbulo medio. Leve enfisema centrolobulillar en los lóbulos superiores. No se observa derrame pleural ni neumotórax. Aorta permeable y de calibre conservado, con placas de ateroma parietales calcificadas y en tronco supraaórticos. El tronco de la arteria pulmonar mide 32 mm. Corazón de tamaño conservado. Leve derrame pericárdico. Calcificaciones en arterias coronarias. Linfonodos mediastínicos de tamaño normal. Pequeña hernia hiatal por deslizamiento. Curva escoliótica de columna dorsal superior de convexidad izquierda.

Impresión:
Signos de bronquiolitis infecciosa.. Bronquiectasias bilaterales. Leve derrame pericárdico. Enfisema pulmonar leve.